Tomografía computada de tórax

Hallazgos:
Árbol traqueo bronquial principal permeable. Retículo y vidrio esmerilado de distribución periférica y con gradiente céfalo-caudal, asociado a pequeños nódulos densos y calcificados, la mayoría perilinfáticos y de morfología dendriforme, de mayor extensión respecto al estudio previo. Se asocian a bronquielectasias en lóbulo medio, língula y ambos lóbulos inferiores. No se observa panalización. Tampoco se observan focos de condensación ni nódulos sospechosos. Superficies pleurales sin alteraciones. Pericardio fino. Corazón de tamaño normal. Calcificaciones coronarias. Hipodensidad septo-apical del VI sugerente de secuela de infarto sin cambios. Grandes vasos mediastínicos de trayectos y calibres normales. Ateromatosis cálcica aórtica y en porciones visibles de troncos supraaórticos. No se observa linfonodos mediastínicos aumentados de tamaño. Linfonodo paratraqueal inferior derecho con calcificación excéntrica. No se observan lesiones óseas de aspecto agresivo. Cambios degenerativos de la columna cervico-dorsal.

Impresión:
Moderada progresión de la osificación pulmonar dendriforme, asociada a algunos signos sugerentes de enfermedad pulmonar intersticial difusa de patrón indeterminado para UIP. Ateromatosis aortocoronaria y supraaórtica. Secuela de infarto septo-apical del VI sin cambios.